Informe de TC de tórax
Hallazgos: Arteria pulmonar de calibre normal, permeable adecuadamente contrastada, alcanza una densidad de 290 UH. Se observan defectos de llene hipodensos en la arteria pulmonar derecha e izquierda principales, centrales que se extienden hacia las arterias segmentarias. Se observa oclusion subtotal del origen de las ramas para los lóbulos inferiores, con escaso contraste periferico. Corazón de límite normal máximo, con relación de VD/VI mayor de 1. Aorta permeable de calibre normal. No se observan adenopatías mediastínicas. Pulmones bien insuflados sin focos de condensación ni masas pulmonares. No se observa derrame pleural. Traquea y bronquios principales permeables.
Impresión: Tromboembolismo pulmonar con compromiso de arteria pulmonar derecha e izquierda, con signos de sobrecarga ventricular derecha.